TC de tórax

Hallazgos:
Tráquea y bronquios fuentes permeables. Tubo traqueal a 22 mm de la carina. Ocupación completa por contenido hipodenso del bronquio lobar inferior izquierdo y bronquios segmentarios. Atelectasia casi completa del lóbulo inferior derecho, completa del lóbulo inferior izquierdo y parcial de lóbulo medio y língula. Nódulo pulmonar sólido con calcificaciones periféricas pequeñas en el segmento anterior del lóbulo superior izquierdo, de 10 mm, sin cambios. Derrame pleural laminar bilateral. No se observa neumotórax. Grandes vasos mediastínicos de calibre normal. Calcificaciones parietales aórticas. Corazón de tamaño normal. Leve a moderado derrame pericárdico, de menor cuantía. Calcificaciones coronarias. No se observaron adenopatías. Sonda enteral avanzada a estómago. Catéter yugular derecho con extremo distal insinuado vena cava superior. Sin lesiones óseas de carácter destructivo.

Impresión diagnóstica:
Atelectasia de lóbulos inferiores, lóbulo medio y língula, con signos de obstrucción bronquial por secreciones del lóbulo inferior izquierdo. Leve a moderado derrame pericárdico, de menor cuantía. Resto sin cambios significativos.